TC de tórax

Descripción de hallazgos:
Vía aérea principal permeable. No se observa focos de condensación ni nódulos pulmonares sospechosos. Pequeño nódulo pulmonar izquierdo de hasta 3 mm calcificados, benignos. No se observa derrame pleural. Grandes vasos del mediastino permeables y de calibre normal. Catéter central izquierdo con extremo distal en aurícula derecha. Corazón de tamaño normal. Linfonodos mediastínicos de tamaño normal. Esqueleto torácico sin lesiones destructivas.

Impresión:
Sin hallazgos patológicos.